TOMOGRAFÍA COMPUTADA DE TÓRAX

HALLAZGOS:
Examen técnicamente adecuado, con buena opacificación de la arteria pulmonar y sus ramas. Defecto de llene intraluminal parcial en bifurcación de arteria pulmonar izquierda para el segmento lingular y basales. Defecto de llene intraluminal total en la arteria pulmonar izquierda para el segmento basal posterolateral, asociado a condensación del segmento basal posterolateral izquierdo, compatible con foco de infarto. Tronco de la arteria pulmonar de 26 mm de diámetro. Relación VD/VI < 1. Ambos valores en rango normal. Grandes vasos mediastínicos sin alteraciones. No se observan linfonodos mediastínicos aumentados de tamaño. Corazón de tamaño normal. Leve derrame pleural izquierdo. Pericardio sin alteraciones. Árbol traqueo-bronquial principal permeable. Esqueleto torácico sin lesiones.

IMPRESIÓN:
Tromboembolismo pulmonar izquierdo segmentario, asociado a infarto pulmonar basal posterolateral ipsilateral. Leve derrame pleural izquierdo.